Hallazgos:
Examen técnicamente adecuado, con buena opacificación de la arteria pulmonar y sus ramas. No se observan defectos de llene en el árbol arterial pulmonar compatibles con trombos. Tronco de la arteria pulmonar de 24 mm de diámetro. Cámaras cardiacas de tamaño conservado, con relación VD/VI < 1. Grandes vasos mediastínicos sin alteraciones. No se observan linfonodos mediastínicos aumentados de tamaño. Superficies pleurales y pericardio sin alteraciones. Árbol traqueo-bronquial principal permeable. Secreciones endotraqueales escasas. Atelectasias basales derechas. Imágenes de vidrio esmerilado de predominio pericisural, perihiliar derecho y bibasal. No se observan imágenes de condensación ni nódulos. Esqueleto torácico sin lesiones traumáticas ni infiltrativas evidentes.

Impresión:
Examen sin evidencias de tromboembolismo pulmonar. Foco de vidrio esmerilado bilateral que impresionan en contexto de un compromiso infeccioso.